Tomografía computada de tórax

Descripción de hallazgos:
Examen técnicamente adecuado, con buena opacificación de la arteria pulmonar y sus ramas. No se observan defectos de llene en el árbol arterial pulmonar compatibles con trombos. Tronco de la arteria pulmonar de 23 mm de diámetro. Cámaras cardiacas de tamaño conservado, con relación VD/VI < 1. Calcificaciones coronarias. Aorta de calibre normal, permeable. Ateromatosis cálcica aórtica y de vasos supra aórticos. Linfonodos mediastínicos paratraqueales inferiores derechos, en ventana aorto pulmonar y subcarinales aumentados de tamaño hasta 14 mm. Adenopatías hiliares bilaterales de hasta 12 mm. Superficies pleurales y pericardio sin alteraciones. Árbol traqueo-bronquial principal permeable. Escasas secreciones en tráquea y bronquios fuentes. Moderado-severo enfisema paraseptal y centroloblillar de predominio en lóbulos superiores, con presencia de bulas de hasta 44 mm en ambos lóbulos inferiores. Esqueleto torácico sin lesiones traumáticas ni infiltrativas evidentes.

Impresión:
Examen sin evidencias de tromboembolismo pulmonar. Moderado-severo enfisema pulmonar de predominio en lóbulos superiores con formación de bulas en ambos lóbulos inferiores. Adenopatías mediastínicas e hiliares bilaterales, inespecíficas. Ateromatosis cálcica aorto-coronaria y de ramas supra aórticas.